HALLAZGOS:
Árbol bronquial principal permeable. Pulmones sin imágenes de condensación. Persisten numerosos nódulos con densidad en vidrio esmerilado en el parénquima pulmonar bilateral sin cambios significativos. Nódulo sólido en el segmento superior del lóbulo inferior derecho, ha tenido cambios progresivos, actualmente mide 9 mm (7 mm). Superficies pleurales y pericárdicas sin alteraciones. Corazón de tamaño normal. Grandes vasos mediastínicos de calibre y trayecto conservado. Tronco de la arteria pulmonar mide 20 mm. Reservorio de quimioterapia con catéter subclavio cuyo extremo distal se ubica en vena innominada. No se observa linfonodos mediastínicos aumentados de tamaño. Esqueleto torácico sin lesiones destructivas ni tramaticas. Nódulos tiroideos sin cambios.

IMPRESIÓN DIAGNÓSTICA:
Nódulo sólido en lóbulo inferior derecho con discreto aumento de tamaño, de aspecto sospechoso. Nódulos pulmonares bilaterales en vidrio esmerilado, sin variaciones. Nódulos tiroideos sin cambios.